Informe de TC de tórax

Hallazgos:
Examen técnicamente limitado hacia las bases pulmonares por artefactos de movimiento. Adecuada opacificación de la arteria pulmonar y sus ramas. No se observan defectos de llene en el árbol arterial pulmonar compatibles con trombos en ramas principales y segmentarias. Tronco de la arteria pulmonar de 23 mm de diámetro. Cámaras cardiacas con relación VD/VI < 1. Cardiomegalia. Grandes vasos mediastínicos sin alteraciones. Ateromatosis aórtica y de ramas supraaórticas. Como variante anatómica se identifica arteria subclavia derecha aberrante. No se observan linfonodos mediastínicos aumentados de tamaño. Derrame pleural bilateral, moderado a derecha y mínimo a izquierda. Sin derrame pericárdico. Árbol traqueo-bronquial principal permeable. Atelectasia parcial del lóbulo inferior derecho. Áreas parcheadas bilaterales y confluentes de focos de condensación y opacidades parenquimatosas en vidrio esmerilado, de predominio en los lóbulos superiores. Esqueleto torácico sin lesiones traumáticas ni infiltrativas evidentes. Marcapasos en el hemitórax superior izquierdo, con electrodos con extremos distales en aurícula y ventrículo derechos. Línea venosa central derecha con extremo distal en la vena cava superior.

Impresión diagnóstica:
Examen sin evidencias de tromboembolismo pulmonar. Los focos de condensación y las opacidades parenquimatosas bilaterales pueden estar en contexto inflamatorio - infeccioso como primera posibilidad diagnóstica. Ateromatosis aórtica y de ramas supraaórticas. Derrame pleural bilateral, mayor a derecha.